HALLAZGOS:
Contraste adecuado de la arteria pulmonar y sus ramas, no se observan trombos. Tronco de la arteria pulmonar de calibre normal. Corazón de tamaño normal. No se observa derrame pericárdico. Muy pequeña hernia hiatal por deslizamiento. No se identifican adenopatías. Vía aérea principal permeable. Foco de condensación nodular en periférico de densidad heterogénea, en contacto con la superficie pleural, ubicado en el segmento basal anterior del lóbulo inferior derecho. No se observa nódulos sospechosos. Sin lesiones óseas de carácter agresivo.

IMPRESIÓN:
Sin evidencias de tromboembolismo pulmonar. Foco de condensación del lóbulo inferior derecho, por su morfología y ubicación puede corresponder a infarto/hemorragia pulmonar en evolución o ser de origen inflamatorio.